Informe de TC de tórax
Hallazgos: Tubo endotraqueal a 5 cm de la carina. Traquea con escasas secreciones. Tubo de drenaje con extremo distal en espacio pleural apical y posterior derecho. Cateter venoso central con extremo distal en auricula derecha. Sonda enteral avanzada a abdomen. Neumotórax derecho leve. Patrón micronodular miliar que impresiona de igual magnitud que estudio previo, asociado a densidad difusa en vidrio esmerilado y engrosamiento septal. Las condensaciones pulmonares que comprometian las zonas mas declives en prono se han modificado con los cambios de posición del paciente, migrando hacia las zonas mas declives en decúbito supino. Quiste del segmento basal anterior del LID levemente de mayor tamaño, mide 11 mm, con otra en la lingula de 9 mm. Leve derrame pleural izquierdo. Adenopatías mediastinicas sin cambios. Grandes vasos mediastínicos de trayecto calibre conservados. Corazón de tamaño normal. No se observa derrame pericárdico. Estructura ósea sin hallazgos patológicos significativos. Hepatomegalia. No se observa ascitis evidente.
Impresión: Neumotórax derecho. Extensas condensaciones pulmonares predominantemente en áreas de declive. Signos de edema pulmonar, con leve derrame pleural izquierdo. Patrón micronodular sin cambios significativos respecto a examen previo. Hepatomegalia.